Hallazgos: Árbol traqueo bronquial principal permeable. No se observan imágenes de condensación. Nódulo del segmento basal lateral del LID de 7 mm, alargado (imagen 85), que puede corresponder a impactación mucosa. Nódulo sólido del segmento superior del LID de 3 mm (imagen 60) y nódulo del segmento basal posterior del LII de 7 mm, poligonal (imagen 86), sin cambios. Corazón de tamaño normal. Grandes vasos mediastínicos de calibre y trayecto conservado. No se observan linfonodos mediastínicos aumentados de tamaño. No se observan lesiones óseas destructivas ni traumáticas en el esqueleto torácico. Hernia hiatal por deslizamiento con ascenso del fondo gástrico.
Impresión diagnóstica: Pequeños nódulos pulmonares que se controlan sin cambios.